Descripción de hallazgos:
Examen técnicamente adecuado, con buena opacificación de la arteria pulmonar y sus ramas. No se identifican defectos de llene que son compatibles con trombos. El tronco de la arteria pulmonar mide 28 mm. Corazón de tamaño normal, con relación VD/VI <1. Sin derrame pericárdico. Adenopatía hiliar derecha de 13 mm. Nódulo tiroideo izquierdo de 33 x 33 x 27 mm con gruesas calcificaciones periféricas, que desplaza la tráquea hacia derecha. Tráquea y bronquios principales permeables. Múltiples opacidades pulmonares bilaterales en vidrio esmerilado de distribución predominantemente periférica que comprometen todos los lóbulos pulmonares. Condensaciones - atelectasias en los aspectos posteriores de lóbulos inferiores y en la língula. La extensión visual del compromiso estimada en aproximadamente menos de un 50% del parénquima pulmonar. No se observan nódulos pulmonares sospechosos. Sin derrame pleural. Estructura ósea sin lesiones de aspecto agresivo. Cambios degenerativos de la columna dorsolumbar moderados. En las porciones visibles del abdomen se identifica leve dilatación de la vía biliar extra hepática y una calcificación gruesa de 6 mm en la cabeza del páncreas. También una calcificación de 3 mm en el seno renal izquierdo.

Impresión:
Examen sin evidencia de tromboembolismo pulmonar. Neumonía multifocal, con patrón altamente sugerente de COVID-19. Condensaciones-atelectasias bibasales. Adenopatía hiliar derecha. Gran nódulo tiroideo izquierdo.